HALLAZGOS: Al comparar con estudio previo persiste el compromiso pulmonar intersticial, sin variaciones significativas. No se han agregado focos de condensación ni nódulos. Tráquea y bronquios principales permeables. Grandes vasos y corazón de calibre y configuración normal. No se observan linfonodos hiliares o mediastínicos aumentados de tamaño. Dilatación esofágica.
IMPRESIÓN: Enfermedad pulmonar intersticial secundaria a colagenopatía sin variaciones significativas al comparar con estudio previo. Dilatación esofágica.